Tomografía computada de tórax

Hallazgos:
Traquea y bronquios principales permeables y de calibre normal. No se observan focos de condensación pulmonar ni imágenes nodulares sospechosas. Imágenes hipodensas, de paredes finas de ubicación centrilobulillar y paraseptal, de predominio apical y periférico, compatibles con enfisema. No hay derrame pleural ni neumo tórax. Cavidades cardiacas de tamaño conservado. No se observa derrame pericárdico. Grandes vasos del tórax de calibre y trayecto normal. No se observan adenopatías hiliares ni mediastínicas. Linfonodo en espacio pre vascular de hasta 6 mm de diámetro menor. Fractura del arco posterior de la 8va costilla derecha, no desplazada. Como hallazgo incidental se observa disminución difusa de la densidad del parénquima hepático.

Impresión diagnóstica:
Examen sin evidencias de lesión contusa en el parenquima pulmonar. Fractura no desplazada del arco posterior de la octava costilla derecha. Enfisema para septal y centrilobulillar Esteatosis hepática difusa.